Tomografía computada de tórax
Descripción de hallazgos: Árbol traqueo-bronquial principal permeable. Tubo traqueal con extremo distal en el bronquio principal derecho. Atelectasia parcial del lóbulo inferior izquierdo. Vidrio esmerilado con patrón en mosaico en segmentos basales del lóbulo inferior derecho. Leve derrame pleural izquierdo, levemente hiperdenso. Corazón de tamaño normal.Superficie pericárdica sin alteraciones Grandes vasos mediastínicos de trayecto y calibre normales. El tronco de la arteria pulmonar mide 20 mm de diámetro. No se observan linfonodos mediastínicos aumentados de tamaño. Fracturas recientes de las apófisis transversas de T2 derecha y T12 izquierda , de los arcos costales laterales de la 4ª,5ª, 6ª, y 7a derechas y del arco costal lateral de la 4ª izquierda, todas sin desplazamiento significativo. Fractura recientes de los arcos costales laterales de la 5ª, 6ª y 7a costillas izquierdas, levemente desplazadas. Fracturas recientes de los arcos costales posteriores de la 8ª a la 12ª costillas izquierdas y de los arcos costales posteriores de la 10ª a 12ª derechas, sin desplazamientos significativos.
Impresión diagnóstica: Intubación monobronquial derecha. Atelectasia parcial del lóbulo inferior izquierdo. Leve derrame pleural izquierdo hiperdenso, puede tener un origen hemático. Vidrio esmerilado en mosaico en los segmentos basales del LID, inespecífico. Múltiples fracturas recientes de arcos costales laterales y posteriores bilaterales, según lo descrito. Fracturas recientes de la apófisis transversa de T2 derecha y T12 izquierda.